TC de tórax

Descripción de hallazgos:
Árbol traqueobronquial principal permeable. Leve engrosamiento difuso de las paredes bronquiales y leve dilatación bronquiolar en los lóbulos inferiores. No se observa focos de condensación ni nódulos pulmonares de aspecto sospechoso. Algunas opacidades en vidrio esmerilado centrolobulillares agrupadas en el segmento anterior del LSD, asociadas a dilatación bronquial y tapones mucosos que estaban presentes en examen previo en similar cuantía No se observa derrame pleural ni engrosamientos pleurales. Disminución del calibre de los vasos en los lóbulos inferiores, ¿bronquiolitis constrictiva?. Grandes vasos mediastínicos de calibre normal. Ateromatosis cálcica aórtica. Corazón de tamaño normal, sin derrame pericárdico. Linfonodos prevasculares levemente aumentados de tamaño aunque menores de 10 mm, sin cambios. Tiroides aumentada tamaño, con nódulos hipodensos de hasta 15 mm. No se observa lesiones óseas sospechosas.

Impresión diagnóstica:
Signos inflamatorios bronquiales en el lóbulo superior derecho. Ateromatosis aórtica. Bocio nodular.